Hallazgos: Tráquea y bronquios principales de calibre normal. Algunas secreciones traqueobronquiales y leve engrosamiento bronquial bilateral. Persisten sin variación de tamaño significativo los pequeños nódulos pulmonares bilaterales de hasta 5 mm, con uno el de mayor tamaño ubicado en segmento superior del lóbulo inferior derecho. No se han agregado nuevas lesiones nodulares pulmonares. Los cambios cicatriciales apicales bilaterales no muestran cambios. Enfisema pulmonar de predominio paraseptal y en regiones superiores, sin cambios. Superficies pleurales y pericardio sin alteraciones. Corazón de tamaño normal. Arteria pulmonar, aorta y troncos vasculares supraaórticos de calibre conservado. No se han agregado adenopatías en mediastino. Reservorio de quimioterapia región pectoral derecha, con catéter yugular derecho con extremo distal en vena cava superior. No se identifican lesiones óseas destructivas en esqueleto torácico.
Impresión: Nódulos pulmonares bilaterales, sin cambios. Enfisema pulmonar estable. Resto del examen sin nuevos hallazgos relevantes.